HALLAZGOS:
Árbol tráqueo-bronquial principal permeable. Tubo orotraqueal a 4 cm de la carina. Moderado derrame pleural bilateral, asociado a condensaciones atelectásicas del parénquima adyacente. No se observan nódulos. No se observa linfonodos mediastínicos aumentados de tamaño. Grandes vasos mediastínicos de trayecto y calibre normal. Corazón de tamaño normal.

IMPRESIÓN DIAGNÓSTICA:
Derrame pleural bilateral. Focos de condensación en ambos lobulos inferiores, Pueden corresponder a focos neumonicos o atelectasia pasiva secundaria al derrame pleural.